TOMOGRAFÍA COMPUTADA DE TÓRAX
DESCRIPCIÓN DE HALLAZGOS: Árbol tráqueo-bronquial principal permeable. Grandes vasos mediastínicos de trayecto y calibre normal. Pulmones levemente hipoinsuflados, sin imágenes de condensación. No se observan nódulos sospechosos de implantes secundarios. Patrón reticular difuso con septos irregularmente engrosados y extensa panalización de predominio periférico y basal. Bronquiectasias por tracción. Escasas áreas de enfisema centrolobulillar apicales. Al comparar con estudio previo ha disminuido significativamente el vidrio esmerilado de predominio apical bilateral. No se observa derrame pleural. No se observa linfonodos mediastínicos aumentados de tamaño. Corazón aumentado de tamaño. Aorta y coronarias con calcificaciones parietales.
IMPRESIÓN DIAGNÓSTICA: Signos de UIP sin cambios significativos en comparación a TC del 2010.